Hallazgos: Árbol traqueo bronquial principal permeable. No se observan imágenes de condenación. Persisten nódulos y opacidades nodulares pulmonares menores de 4 mm, sin variaciones. La opacidad nodular de 6 mm en vidrio esmerilado en segmento superior del lóbulo inferior izquierdo se mantiene con las mismas dimensiones. Enfisema paraseptal apical leve bilateral. No se observa derrame pleural. Grandes vasos mediastínicos de calibre conservado. Corazón y pericardio sin cambios. No se observan linfonodos mediastínicos aumentados de tamaño. Esqueleto torácico sin lesiones.
Impresión diagnóstica: Pequeños nódulos y opacidades nodulares pulmonares bilaterales estables en tamaño. Enfisema leve.